TC DE TÓRAX

HALLAZGOS:
Vía aérea principal permeable, con engrosamiento de las paredes de la vía aérea principal. No se observa focos de condensación. Nódulos calcificados de 2 mm en el segmento anterior del lóbulo superior izquierdo (imagen 91), en el segmento superior del lóbulo inferior derecho (109) y de 3 mm en el segmento basal lateral del lóbulo inferior izquierdo (imagen 199), sin cambios. No han aparecido otros nódulos. No se observa derrame pleural. Grandes vasos del mediastino permeables. Dilatación y defectos de llene hipodensos en ramas de la arteria pulmonar para el segmento basal posterior del lóbulo inferior derecho y para el segmento basal lateral del lóbulo inferior izquierdo compatible con trombos, en este estudio no angiográfico no presentes en examen previo. Tronco de la arteria pulmonar de calibre normal. Corazón de tamaño normal, sin derrame pericárdico. No se observa adenopatías. Tiroides con un nódulo hipodenso en el lóbulo izquierdo. Reservorio en la región pectoral derecha, con extremo distal de catéter en vena cava superior. No se observa lesiones óseas infiltrativas. Nódulo sólido subcutáneo pectoral inferior izquierdo de 8 mm

IMPRESIÓN:
Tromboembolismo pulmonar de aspecto reciente segmentario bilateral sin signos de sobrecarga ventricular derecha. Pequeños nódulos calcificados pulmonares izquierdos, sin cambios. Nódulo tiroideo izquierdo.